Tomografía computada de tórax

Hallazgos:
En el lóbulo superior izquierdo se observa una masa pulmonar de 7.4 x 6.3 x 5.7 cm. Adyacente a este se observa un nódulo de 1.9 cm y en la región posterior, en el segmento superior del lóbulo inferior izquierdo, se observa una masa de base pleural de 3.3 cm. La masa de mayor tamaño visible presenta estructura heterogénea y múltiples estructuras vasculares en su interior. En el segmento posterior del lóbulo inferior derecho se visualiza un nódulo de 8 mm y en el izquierdo otro nódulo de similar tamaño y ubicación. Nódulo subpleural de 8 mm en el lóbulo superior derecho. Nódulo de 7 mm en el segmento apical del lóbulo superior derecho. Se comparó con examen de Noviembre del 2008, observándose que la masa del lóbulo superior izquierdo no estaba presente. Los dos nódulos basales, el nódulo del lóbulo superior izquierdo y la masa posterior izquierda eran visibles en ese examen y no presentan importantes variaciones. Moderado enfisema pulmonar de predominio centrolobulillar. Múltiples linfonodos mediastínicos, todos ellos menores de 1 cm. Linfonodos paraaorticos aumentados de tamaño, el mayor de ellos de 9 mm. No se observan lesiones óseas de aspecto lítico. Nódulo suprarrenal izquierdo de 3,3 cm que no estaba presente en estudio anterior

Impresión:
Nódulos pulmonares bilaterales, que estaban presentes en estudio del año 2008 y no presentan importantes cambios. Aparición de una masa en el lóbulo superior izquierdo asociado a un nódulo suprarrenal izquierdo. Se sugiere evaluación histológica dado que no se puede descartar un primario pulmonar. Linfonodos paraaorticos aumentados de tamaño, sin variaciones al comparar con estudio anterior. Enfisema pulmonar. Ateromatosis aórtica.